Antecedente clínico: Dolor epigástrico. Baja de peso . Hallazgos Tráquea y bronquios principales permeables. Nódulo sub sólido de 5 mm de diámetro en el segmento apicoposterior de lóbulo superior izquierdo (imagen 51-96). Grandes vasos mediastínicos de trayecto y calibre normales. Calcificaciones parietales aórticas. Cardiomegalia leve. Calcificaciones en arteria coronaria. Pericardio fino. Pequeños nódulos tiroideos hipodensos mayor de 2 mm en polo inferior izquierdo. Espondilosis dorsal.

Impresión:
Pequeños nódulos pulmonares sub sólidos de naturaleza determinada. Ateromatosis cálcica aórtica y coronaria.